INFORME DE TC DE TÓRAX
HALLAZGOS: Arbol traqueobronquial permeable, de calibre conservado. Vía venosa central ingresando por vena subclavia izquierda con extremo ubicado a nivel de vena cava superior. No identifico linfonodos mediastínicos aumentados de volumen. Estructuras vasculares mediastínicas sin alteraciones. Arteria pulmonar de calibre conservado. Corazón de tamaño normal, leve cantidad de derrame pericárdico el cual ha disminuido con respecto a examen previo. En comparación con examen previo se observa aumento del compromiso del intersticio axial y periférico. Derrame pleural izquierdo de cuantía importante, no visible en examen anterior. Las lesiones descritas en cuerpos vertebrales no han variado significativamente.
IMPRESIÓN DIAGNÓSTICA: Disminución del derrame pericárdico, actualmente en leve cuantía. Aumento de las imágenes del compromiso intersticial y aumento del derrame pleural izquierdo. No es posible precisar con este método si corresponde a linfangitis carcinomatosa o edema pulmonar cardiogénico.